Tomografía computada de tórax
Descripción de hallazgos: Examen técnicamente adecuado, con buena opacificación de la arteria pulmonar y sus ramas. No se observan defectos de llene endovasculares en el árbol arterial pulmonar compatibles con trombos. Tronco de la arteria pulmonar de 32 mm de diámetro, las ramas arteriales pulmonares segmentarias se encuentran aumentadas de calibre. La Relación VD/VI es > 1. Resto de grandes vasos mediastínicos sin alteraciones. No se observan linfonodos mediastínicos aumentados de tamaño. Corazón aumentado de tamaño, dependiente de cavidades derechas. Pericardio sin alteraciones. Algunas placas pleurales calcificadas hacia anterior bilaterales y postero-lateral derecho. Árbol traqueo-bronquial principal permeable. Opacidades reticulares periféricas. Atelectasias subsegmentarias en lóbulo superior derecho y lóbulo medio. No se observan imágenes de condensación ni nódulos sospechosos. Cambios degenerativos en columna dorsal. Aumento de tamaño de la glándula tiroides con algunos nodulos. Granulomas esplénicos calcificados. Pequeña hernia diafragmática posterior derecha con contenido adiposo.
Impresión diagnóstica: Examen sin evidencias de tromboembolismo pulmonar. Aumento de calibre de la arteria pulmonar. Cardiomegalia. Placas pleurales calcificadas, sugerentes de enfermedad por exposición a asbesto. Bocio nodular.